Tomografía computada de tórax

Descripción de hallazgos:
La masa hiliar derecha ha aumentado de tamaño especialmente en el diámetro anteroposterior, previamente media 6.5 x 6.1 y actualmente mide 6.5 x 6.4. Un diámetro algo más superior, donde la masa media 4.9 actualmente mide 5.9 cm. Persiste también la imagen de invasión de la vena pulmonar superior derecha, aurícula izquierda y de la arteria pulmonar para el lóbulo inferior. El lumen del bronquio del segmento anterior del lóbulo superior derecho persiste ocupado por densidad de partes blandas y no es visible el bronquio para el segmento posterior. Compromiso pulmonar intersticial sin variaciones significativas. Adenopatía mediastínica prevascular de 2.3 cm, sin cambios de tamaño. No se observa derrame pleural ni pericárdico.

Impresión diagnóstica:
Aumento de tamaño de la masa hiliar derecha al comparar con estudio anterior. No se observan otros cambios.